Hallazgos: Árbol traqueo bronquial principal permeable. Pulmones adecuadamente insuflados, sin imágenes de condensación ni nódulos de más de 3 mm. Superficies pleurales y pericardio sin alteraciones. Corazón de tamaño normal. Grandes vasos mediastínicos de trayecto y calibre normales. El tronco de la arteria pulmonar mide 22 mm y la aorta ascendente mide 26 mm. Catéter con reservorio en la pared torácica izquierda, con catéter en vena innominada. No se observan linfonodos mediastínicos de más de 10 mm de diámetro. Esqueleto torácico sin lesiones destructivas.
Impresión: Examen sin evidencias de diseminación de enfermedad de base.